TC de tórax

Hallazgos:
Árbol traqueo- bronquial principal permeable. Artefacto por movimiento respiratorio. No se observan focos de condensación ni nódulos sospechosos. Nódulos pulmonares calcificados bilaterales, benignos. Atelectasias bibasales. Leve derrame pleural bilateral. No se observa derrame pericárdico. Corazón de tamaño aumentado. Ateromatosis cálcica de arterias coronarias. Tronco de la arteria pulmonar mide 32 mm. Aorta de trayecto y calibre normal. Ateromatosis cálcica de la aorta, con moderada calcificación valvular aórtica. Calcificación del anillo mitral. Marcapasos en el tercio superior del hemitórax izquierdo con electrodos continuos en aurícula y ventrículo derechos. No se observa adenopatías mediastínicas. Esqueleto torácico sin lesiones traumáticas ni destructivas.

Impresión:
Leve derrame pleural bilateral. Cardiomegalia. Calcificación del anillo mitral. Dilatación del tronco de la arteria pulmonar, lo que puede estar en contexto de hipertensión pulmonar. Ateromatosis cálcica aorto-coronaria.